TC de tórax

Descripción de hallazgos:
Contraste adecuado de la arteria pulmonar y sus ramas. Defecto de llenado hipodenso central en rama interlobar derecha con extensión a rama para el compatible con trombo de aspecto reciente. Destaca dilatación de la arteria pulmonar, mide 33 mm, sus ramas principales también están dilatadas y se observa amputación brusca de las ramas lobares y segmentarias, especialmente a derecha, con algunos defectos de llenado periféricos y otros tipo membrana en las ramas para el lóbulo inferior derecho, las que son casi filiformes. Corazón globalmente aumentado de tamaño, con dilatación de cámaras izquierdas y leve de la aurícula derecha; leve derrame pericárdico. Aorta de calibre normal, permeable, con calcificaciones parietales. Leve derrame pleural izquierdo. No se observa adenopatías. Vía aérea principal permeable. Leve engrosamiento bronquial bilateral. No se observa focos de condensación. Nódulo sólido de 14 mm con una calcificación central adosado a la pleura en el segmento basal lateral del lóbulo inferior derecho, sin cambios, de aspecto benigno. Patrón de atenuación en mosaico pulmonar bilateral con menor calibre de las estructuras vasculares en las áreas hipodensas. Cisura de la vena ácigos, como variante anatómica. Catéter central periférico derecho con extremo en vena cava superior y marcapasos subclavicular izquierdo con extremo de electrodo en VD. Fractura con acuñamiento de la plataforma superior de L1, con preservación del alineamiento del muro posterior vertebral. Secuelas de fracturas costales izquierdas. Contenido hiperdenso en el lumen del tercio medio del esófago, posiblemente corresponda a una cápsula. Lesión quística en relación a la cola pancreática de 52 mm. Quiste de aspecto simple cortical renal izquierdo.

Impresión diagnóstica:
Hallazgos compatibles con tromboembolismo pulmonar crónico con signos de hipertensión pulmonar secundaria y tromboembolismo pulmonar agudo lobar y segmentario derecho sobreagregado. Cardiomegalia. Leve derrame pleural izquierdo. Lesión quística de la cola de páncreas, estable. Fractura de L1.